TC DE TÓRAX

HALLAZGOS:
La tráquea y los bronquios principales se ven permeables, el bronquio lobar inferior derecho presenta el lumen completamente ocupado por material hipodenso. Hay una alteración difusa de la vía aérea, con múltiples imágenes de impactación mucosa bilaterales, áreas de estenosis de los lúmenes bronquiales. La densidad del parénquima pulmonar se ve marcadamente disminuida en el pulmón izquierdo, especialmente en su lóbulo inferior, en el lóbulo medio y en el segmento basal anterior del lóbulo inferior derecho. Estas áreas hipodensas presentan menor calibre de los vasos. No se observa áreas de condensación ni signos de fibrosis pulmonar. No se demostró nódulos pulmonares. No hay derrame pleural. La arteria pulmonar es de calibre normal, a nivel del tronco, con disminución importante del calibre de la arteria interlobar izquierda en relación a la alteración descrita de su parénquima pulmonar. Aorta torácica de calibre normal. Corazón de tamaño normal. Marcapasos tricameral con dos extremos a nivel de la orejuela y aurícula derechas y el tercero a nivel del ventrículo derecho. No hay derrame pericárdico significativo. Leve dilatación del esófago torácico. Se observa un nódulo sólido en el lóbulo tiroídeo izquierdo, de 3 cm de diámetro.

IMPRESIÓN:
Los hallazgos descritos a nivel de la vía aérea son compatibles con un patrón de bronquiolitis obliterativa, probablemente crónica, dados los cambios descritos en el lecho vascular, especialmente en el pulmón izquierdo. Ocupación del lumen del bronquio lobar inferior derecho ¿tapón mucoso? ¿cuerpo extraño? Marcapaso tricameral, llama la atención la ubicación de dos de los electrodos a nivel de aurícula derecha. Nódulo tiroídeo izquierdo.